Tomografía computada de tórax

Descripción de hallazgos:
Vía aérea principal permeable. No se observan imágenes de condensación. Atelectasias subsegmentarias en lóbulos inferiores. No se observa derrame pleural ni neumotórax. Grandes vasos mediastínicos de trayecto y calibre conservados. Corazón de tamaño normal. Calcificaciones en arterias coronarias. No se observan linfonodos hiliares ni mediastínicos mayores de 10 mm. Fracturas costales antiguas de los arcos posteriores 4º, 5º y 6º a izquierda.

Impresión diagnóstica:
Atelectasias subsegmentarias bibasales. Ateromatosis cálcica de arterias coronarias. Fracturas costales antiguas a izquierda.